TC de tórax
Descripción de hallazgos: Acentuado artefacto por movimiento respiratorio, que disminuye la calidad de imagen. Vía aérea principal permeable, con algunas secreciones. Tubo traqueal a de la carina. Pequeños focos de condensación y vidrio esmerilado periféricos en los lóbulos superiores y en los segmentos basales de los lóbulos inferiores, estos últimos han disminuido levemente de tamaño. No se observa derrame pleural. Tiroides aumentada de tamaño, con nódulos hipodensos a izquierda. Grandes vasos mediastínicos de calibre normal, permeables. Corazón de tamaño normal, no se observa derrame pericárdico. Tampoco se identificaron adenopatías hiliares ni mediastínicas. Sonda enteral avanzada a abdomen. Catéteres centrales sin cambios de posición. Leve disminución de tamaño de la lesión mamaria izquierda, mide aproximadamente 20 x 19 mm, con algunos nodulillos satélite. Linfonodos mamarios y axilares bilaterales de hasta 11 mm. Sin lesiones óseas de carácter agresivo.
Impresión: Leve disminución del compromiso pulmonar bilateral y del tamaño de la lesión mamaria izquierda. Resto sin cambios significativos.